Informe de TC de tórax

Antecedentes clínicos:
Estudio prequirúrgico, estenosis aórtica severa.

Hallazgos:
Vía aérea principal permeable. No se observa focos de condensación ni nódulos pulmonares sospechosos. Nódulos paracisurales compatibles con linfonodos intrapulmonares. No se observa derrame pleural ni neumotórax. Grandes vasos mediastínicos de calibre conservado. Extensas calcificaciones en el plano valvular aórtico (cuantificación de calcio de la válvula aórtica de 2429,6). No se observa compromiso ateromatoso cálcico en la raíz aórtica, la aorta ascendente ni en los troncos supraaórticos. Corazón levemente aumentado de tamaño, sin derrame pericárdico. No se observa adenopatías mediastínicas. Esqueleto torácico sin lesiones de tipo infiltrativo.

Impresión:
Signos de valvulopatía aórtica.